TOMOGRAFÍA COMPUTADA DE TÓRAX

DESCRIPCIÓN DE HALLAZGOS:
Árbol tráqueo-bronquial principal permeable. Grandes vasos mediastínicos de trayecto y calibre normal. Pulmones bien insuflados, sin imágenes de condensación. Tenue banda atelectásica subsegmentaria en el LSD. Pequeño quiste enfisematoso en el segmento anterior del LSD. Persisten sin variaciones los nódulos bilaterales menores de 3 mm. Se observa un nódulo en la língula de 2 mm que no era evidente en estudios previos. No se observa derrame pleural. No se observa linfonodos mediastínicos aumentados de tamaño. Corazón de tamaño normal. Implantes mamarios bilaterales.

IMPRESIÓN DIAGNÓSTICA:
Nódulos pulmonares bilaterales estables y uno pequeño de aparición reciente, de naturaleza indeterminada. Atelectasia subsegmentaria y quiste enfisematoso en el LSD.